Informe de TC de tórax
Hallazgos: Árbol traqueo-bronquial principal permeable. Tubo endotraqueal con su extremo distal a 30 mm de la carina. Ascenso del hemidiafragma derecho. Atelectasia con condensación parcial de los segmentos superior y basales del lóbulo inferior derecho. Atelectasias subsegmentarias basales izquierdas. No se identifican otras imágenes de condensación ni nódulos sospechosos. Leve derrame pleural derecho. Derrame pleural laminar izquierdo. Corazón de tamaño normal. Pericardio sin alteraciones. Grandes vasos mediastínicos de trayecto y calibre normales. No se observan linfonodos mediastínicos aumentados de tamaño. Esqueleto torácico sin lesiones traumáticas ni destructivas. Catéter venoso central yugular derecho con extremo distal en vena cava superior. Sonda enteral con su extremo distal en estómago.
Impresión diagnóstica: Ascenso diafragmático derecho. Atelectasia con condensación en el lóbulo inferior derecho. Bandas atelectásica basales izquierdas. Leve derrame pleural derecho.